INFORME DE TC DE TÓRAX

HALLAZGOS:
Vía aérea principal permeable. No se observa focos de condensación. Pequeño nódulo de 3 mm peribronquiolar en el segmento basal lateral del lóbulo inferior derecho, sin cambios. No se observa otros nódulos. Grandes vasos mediastínicos permeables y de calibre conservado. Reservorio de quimioterapia pectoral derecho con extremo de catéter en vena cava superior. Corazón de tamaño normal, no se observa derrame pericárdico. Linfonodos mediastínicos normales. Esqueleto torácico sin lesiones destructivas. Lesiones escleróticas de aspecto no agresivo en el cuarto y noveno arcos costales izquierdos, sin cambios.

IMPRESIÓN:
Sin evidencia de diseminación secundaria.